TC DE TÓRAX
HALLAZGOS: Árbol traqueo-bronquial principal permeable. Pulmones adecuadamente insuflados, sin imágenes de condensación. Tenue opacidad en vidrio esmerilado en segmento anteromedial de LII, adyacente al borde lateral de la aorta, inespecífico. Nódulo sólido de 4 mm (imagen 194) en LM. Nódulo de 5 mm adosado a la cisura y de morfología triangular en el lóbulo inferior izquierdo (imagen 172) con el aspecto de un linfonodo intrapulmonar. Nódulos calcificados bilaterales, benignos. Grandes vasos mediastínicos de trayecto y calibre normales. Placas cálcicas en cayado, aorta descendente y arteria subclavia izquierda. Superficies pleurales y pericardio sin alteraciones. Corazón de tamaño normal. Calcificaciones en vasos coronarios. No se observan linfonodos mediastínicos ni axilares aumentados de tamaño. Calcificación de algunos ganglios axilares izquierdos. Esqueleto torácico sin lesiones traumáticas ni infiltrativas evidentes .Cambios degenerativos en columna dorsal. Nódulos tiroideo hipodensos bilaterales de hasta 7 mm.
IMPRESIÓN: Pequeño nódulo pulmonar derecho, de naturaleza indeterminada. Ateromatosis cálcica aorto-coronaria y de vasos supraaórticos. Nódulos tiroideos.